Tomografía computada de tórax
Descripción de hallazgos: Árbol traqueo-bronquial principal permeable. Pulmones sin imágenes de condensación ni nódulos sospechos. Nódulo calcificado de 9 mm en el LSI. Atelectasia subsegmentaria basal derecha. Superficies pleurales y pericardio sin alteraciones. Corazón de tamaño normal. Grandes vasos mediastínicos de trayecto y calibre normales. Placas ateromatosas calcificadas de vasos supraaórticos y coronarios. No se observan linfonodos mediastínicos aumentados de tamaño. Esqueleto torácico sin lesiones traumáticas ni infiltrativas. Si bien estudio no es con protocolo para estudio de tromboembolismo existe un dudoso defecto de llene en origen de arterias basales para lobulo inferior derecho.
Impresión diagnóstica: Atelectasia subsegmentaria basal derecha. Dudoso defecto de llene en origen de arterias basales para lobulo inferior derecho, si clinicamente la sospecha de tromboembolismo pulmonar existe, se sugiere estudiar con protocolo dirigido. Ateromatosis de vasos supraaórticos y coronarios.